INFORME DE TC DE TÓRAX
DESCRIPCIÓN DE HALLAZGOS: Árbol tráqueo-bronquial principal permeable. Pulmones bien insuflados Grandes vasos mediastínicos de trayecto y calibre normal. Se observa importante disminución del tamaño de adenopatías subcarinales e hiliares izquierdas vistas en TC del 08/02/2011. La subcarinal de mayor tamaño mide aproximadamente 2,5 cm en su eje mayor y la hiliar aproximadamente 2,9 cm. Linfonodo paratraqueal superior derecho sin cambios significativos Disminución de bandas atelectásicas observadas en ambos lóbulos inferiores. Nódulos pulmonares vistos previamente no presentan cambios significativos en su tamaño. Nódulo de 6 mm en el segmento basal lateral del LII, donde existía una banda atelectásica. No se observan sombras de condensación, derrame pleural ni neumotórax. Corazón de tamaño normal.